Informe de TC de tórax
Hallazgos: Vía aérea principal permeable. Pequeño nódulo de 3 mm en segmento anterior del LSD sin cambios. Pequeño nódulo de 3 mm en el segmento anterior del lóbulo superior izquierdo, sin variaciones. No se observa derrame pleural. Aorta torácica y tronco de la arteria pulmonar de calibre normal. Corazón de tamaño normal. No se observan linfonodos mediastínicos aumentados de tamaño. Discreta hernia hiatal por deslizamiento. Reservorio de quimioterapia en pared torácica anterior izquierda con catéter con extremo en vena cava superior. Disminución del calibre de la vena braquiocefálica izquierda en relación al trayecto del catéter.
Impresión: Pequeños nódulos pulmonares estables en su tamaño.